TC de tórax
Hallazgos: Tráquea y bronquios principales de calibre normal, permeables. Discreto engrosamiento de las paredes bronquiales. No se identifica lesiones nodulares pulmonares ni áreas de condensación. Mínimo enfisema pulmonar paraseptal. Banda lineal parenquimatosa en segmento anterior de lóbulo superior derecho. Tenue vidrio esmerilado pulmonar bilateral en lóbulos inferiores, algo mayor a derecha. Mínimo retículo subpleural en el segmento lateral del lóbulo medio, inespecífico. Superficies pleurales lisas, sin derrame. Corazón de tamaño y configuración normales. Extensas calcificaciones en arterias coronarias. Arteria pulmonar de calibre normal. Aorta de calibre y trayecto normales, con múltiples placas de ateroma calcificadas en las paredes, así como en los troncos supraaórticos, determinando disminución de calibre de aproximadamente un 50% del segmento proximal de la arteria subclavia izquierda. No se identifica adenopatías mediastínicas ni axilares. Muy pequeños nódulos hipodensos tiroideos bilaterales. No se identifica lesiones óseas de carácter destructivo. Secuela de fractura del cuarto arco costal anterior izquierdo.
Impresión: Control Ca gástrico operado, sin evidencias de compromiso metastásico por su enfermedad de base. Vidrio esmerilado en lóbulos inferiores, probablemente inflamatorio. Ateromatosis aortocoronaria y de troncos supraaórticos.